Hallazgos: Árbol traqueo-bronquial principal permeable, con secreciones en bronquio fuente derecho. bronquiectasias quísticas y cilíndricas en el segmento anterior del lóbulo superior izquierdo y en la língula. Atelectasia lobar inferior derecha y segmentarias del LM y LII. No se observan focos de condensación ni nódulos. Moderado derrame pleural bilateral mayor a derecha, sin signos de loculación. Neumotórax laminar derecho. Superficies pleurales y pericardio sin alteraciones Corazón de tamaño normal. Grandes vasos mediastínicos de trayecto y calibre normales. Adenopatías mediastínicas subcarinales de hasta 15 mm. Esqueleto torácico sin lesiones infiltrativas. Enfisema de partes blandas de la pared torácica y región cervical bilateral. Catéter venoso yugular derecho con extremo distal en vena cava superior. Hernia hiatal con ascenso del fondo y parte del cuerpo gástrico al tórax, sobre la fundoplicatura. Las paredes del fondo gástrico ascendido están significativamente adelgazadas, casi imperceptibles, sin embargo, no se observa colecciones mediastínicas ni neumomediastino.
Impresión diagnóstica: Hernia hiatal operada, con signos de isquemia parietal del segmento gástrico ascendido del tórax. Derrame pleural bilateral moderado mayor a derecha. Neumotórax laminar derecho. Atelectasia lobar inferior derecha y segmentarias del LM y LII. Adenopatías subcarinales.